TC de tórax
Hallazgos: Árbol traqueo-bronquial permeable. Engrosamiento difuso de las paredes bronquiales. Pulmones con enfisema paraseptal sustancial, con bulas de hasta 33 mm y centrolobulillar confluente. No se observa focos de condensación. de línea opacidad nodular focal de 7 mm en el segmento apical del lóbulo superior derecho (imagen 74). Opacidad en banda pulmonar adyacente al arco aórtico. Sin derrame pleural. Superficie pericárdica sin alteraciones. Corazón de tamaño normal. Grandes vasos mediastínicos de trayecto conservados. Aorta con calcificaciones parietales. Dilatación de aorta ascendente con 40 mm de diámetro. No se observa linfonodos mediastínicos de tamaño aumentado. Esqueleto torácico sin lesiones infiltrativas ni traumáticas evidentes.
Impresión: Enfisema pulmonar extenso. Dilatación de aorta ascendente. Pequeña opacidad pulmonar focal apical derecha, de naturaleza indeterminada. Ateromatosis aórtica.